Informe de TC de tórax
Descripción de hallazgos: Árbol tráqueo-bronquial principal permeable. Grandes vasos mediastínicos de trayecto y calibre normal. Aorta ascendente de 33 mm de diámetro. Aorta descendente de 26 mm de diámetro. Tronco arteria pulmonar de 27 de diámetro. Pulmones bien insuflados, sin imágenes de condensación ni nódulos. Patrón reticular bilateral con áreas de panal de abeja de predominio basal y periférico. Bronquiectasias y bronquioloectasias por tracción. Se observa una progresión en relación a estudio realizado el año 2009. No se observa derrame pleural. No se observan linfonodos mediastínicos mayores de 10 mm. Corazón de tamaño normal. Placas de calcio en aorta y coronarias. Osteofitos en cuerpo vertebral a nivel de L2.
Impresión: Signos de enfermedad pulmonar intersticial con patrón tipo UIP. Ateromatosis aorta y coronarias. Espondilosis dorsal.